HALLAZGOS: Árbol traqueo-bronquial principal permeable. Tráquea con morfología en vaina de sable, que puede estar en contexto de enfermedad pulmonar obstructiva crónica. Enfisema pulmonar paraceptal y centro acinar de predominio en lóbulos superiores. Foco de relleno alveolar periférico en el segmento basal posterior del lóbulo inferior derecho. Opacidades reticulares subpleurales en la porción declive de ambos lóbulos inferiores. No se observa derrame pleural. Corazón aumentado de tamaño. Ateromatosis de arterias coronarias. Pericardio sin alteraciones. Aumento de calibre del tronco de la arteria pulmonar, mide 34 mm. Grandes vasos mediastínicos de trayecto y calibre normales. Ateromatosis aórtica. Adenopatías mediastinocas pretraqueales, paratraqueales y sub aórticas de hasta 10 mm. Esqueleto torácico sin lesiones traumáticas ni infiltrativas evidentes. Espondilosis dorsal.
IMPRESIÓN: Foco de relleno alveolar en el lóbulo inferior derecho, que puede estar en contexto de cuadro inflamatorio-infeccioso en evolución. Enfisema pulmonar. Adenopatias mediastinicas. Aumento de calibre del tronco de la arteria pulmonar que puede estar en contexto de hipertensión pulmonar. Cardiomegalia. Ateromatosis aórtica y de arterias coronarias.